Informe de TC de tórax
Descripción de hallazgos: Árbol traqueo bronquial principal permeable. Pulmón derecho transplantado con hiperinsuflación compensatoria, que presenta bandas atelectásicas subsegmentarias, hacia sus segmentos basales. Pulmón izquierdo con fibrosis avanzada, caracterizada por presencia de extenso panal, presencia de bronquioloectasia y opacidades reticulares intralobulillares. No se observan imágenes evidentes de condensación ni nódulos sospechosos. Corazón desplazado hacia la izquierda, aumentado de tamaño, con crecimiento auricular. No se observa derrame pericárdico. Tronco principal de la arteria pulmonar de calibre aumentado, que mide 32 mm. Trombo calcificado de la arteria pulmonar izquierda principal, sin variaciones significativas. Restantes grandes vasos mediastínicos son de trayecto y calibre normales. Placas calcificadas parietales de la aorta descendente. No se observan linfonodos mediastínicos aumentados de tamaño. No se observa derrame pleural ni neumotórax. Fracturas por aplastamiento de los cuerpos vertebrales de D5, D7, D12 y L1, estas dos últimas no presentes en examen previo. Fracturas costales derechas, con compromiso del arco anterior de la 2ª costilla derecha no presente en examen previo. Cálculos vesiculares calcificados.
Impresión: Fracturas costales derechas y por aplastamiento de cuerpos vertebrales dorsales y lumbar, algunas de ellas no presentes en examen previo. Colelitiasis. Resto del examen sin variaciones significativas.